TC de tórax

Hallazgos:
Neumotórax izquierdo de leve cuantía, no asociado a desplazamiento de las estructuras del mediastino. Neumomediastino, distribuido en la región prevascular con extensión a los planos profundos del cuello. Tubo pleural por vía intercostal izquierda con extremo distal en la grasa mediastínica anterior. Atelectasia pasiva con bronquios permeables de los segmentos basales del lóbulo inferior izquierdo, atelectasia subsegmentaria compresiva basal posterior del lóbulo inferior derecho. Leve enfisema paraseptal en ambos vértices pulmonares. Fractura moderadamente desplazada del cuarto arco costal lateral izquierdo. Moderado enfisema de las partes blandas del hemitórax izquierdo y cervical inferior. Las imágenes de abdomen superior muestran pequeños cálculos en el seno renal derecho, y un quiste exofítico de la corteza renal derecha. Escasa calcificación del arco aórtico.

Impresión diagnóstica:
Neumotórax izquierdo leve, asociado a neumomediastino y enfisema de la partes blandas de la pared torácica y del cuello. Fractura costal izquierda. Mínimo enfisema pulmonar.